TC DE TÓRAX

HALLAZGOS:
Árbol tráqueo-bronquial principal de calibre normal y permeable. Pulmones bien insuflados, sin condensación. Nódulo de 4 mm en vidrio esmerilado, con calcificación puntiforme periférica en el segmento posterior del lóbulo superior derecho. Dos nódulos de 3 mm en el segmento anterior del lóbulo superior izquierdo. No hay derrame pleural ni neumotórax. Aorta toráxica, troncos arteriales supra aorticos y arteria pulmonar de calibre normales y permeables. Corazón de tamaño normal, sin derrame pericardico. No se observa linfonodos mediastínicos mayores a 10 mm.

IMPRESIÓN:
Pequeños Nódulos en el lobulo superior derecho y lobulo superior izquierdo, de naturaleza indeterminada.